Tomografía computada de tórax

Descripción de hallazgos:
Árbol traqueo-bronquial principal permeable. Masa pulmonar izquierda que infiltra hacia al hilio y mediastino, que envuelve el bronquio fuente izquierdo, con múltiples nódulos periféricos de tamaño variable que se distribuyen al azar en forma bilateral, asociado a múltiples áreas en vidrio esmerilado. No se observa derrame pleural. Signos de leve cantidad de derrame pericárdico. Corazón de tamaño normal. Grandes vasos mediastínicos de disposición normal. Múltiples adenopatías hiliares, subcarinales, paratraqueales y periaorticas de hasta 14 mm. Esqueleto torácico sin lesiones destructivas evidentes. Incidentalmente se identifican masas suprarrenales bilaterales, posiblemente relacionado a diagnóstico de referencia, ya vistos en TC del 08-11-16

Impresión:
Masa pulmonar izquierda con compromiso mediastínico e hiliar con múltiples implantes secundarios y adenopatías bilaterales. Los focos en vidrio esmerilado pueden corresponder a cuadro inflamatorio-infeccioso asociado.